Informe de TC de tórax

Antecedentes clínicos:
Neoplasia renal del año 2010, de tiroides del año 2013 y neoplasia mamaria izquierda operada en agosto de 2018. Adenopatías axilares.

Descripción de hallazgos:
Tráquea y bronquios permeables. No ha aparecido focos de condensación ni nódulos sospechosos. Superficies pleurales normales. Aorta torácica y arteria pulmonar de calibre conservado. Corazón de tamaño normal. Linfonodos hiliares o mediastínicos de tamaño normal, sin variaciones. Cambios quirúrgicos en la mama izquierda con engrosamiento del plano cutáneo y aumento de densidad del tejido adiposo. En la región axilar izquierda se observa una lesión nodular de límites imprecisos, con centro menor densidad con aspecto de una colección, y aumento de densidad del tejido adyacente, de aspecto inflamatorio. Adyacente a esta se observan adenopatías de hasta 9 mm, de contornos bien delimitados. Estructura ósea sin lesiones destructivas o infiltrativas.

Impresión:
Neoplasia mamaria izquierda operada. Cambios quirúrgicos. Lesión nodular axilar izquierda que impresiona corresponder a una lesión inflamatoria con una colección central. Adenopatías regionales. Se sugiere controlar.